TC de tórax
Hallazgos: Arbol traqueo-bronquial principal permeable. No se observan focos de condensación. Pequeños nódulos pulmonares calcificados, sin cambios. Pleura y pericardio sin alteraciones. Corazón de tamaño conservado. Grandes vasos mediastínicos de trayecto y calibre conservados No se identifican linfonodos mayores a 10 mm No se observan lesiones óseas destructivas
Impresión diagnóstica: Examen sin evidencias de diseminación secundaria.